Informe de TC de tórax
Hallazgos: Vía aérea principal permeable. Pequeños traqueoceles posterolaterales derechos. No se observa focos de condensación. Persisten los pequeños nódulos pulmonares bilaterales previamente descritos de hasta 4 mm sin variaciones. No han aparecido nuevos nódulos. Banda parenquimatosa densa lingular de aspecto residual. Imagen pulmonar quística de 8 mm en el lóbulo superior derecho. Fenómenos atelectásicos en lóbulo medio y LSD. No se observa derrame pleural. Grandes vasos del mediastino de calibre y trayecto conservados. Corazón de tamaño normal. Los linfonodos mediastínicos previamente descritos por sobre el nivel de la carina no muestran variaciones significativas. Algunos de los linfonodos periesofágicos que medían hasta 10 mm han disminuido levemente de tamaño, actualmente hasta 8 mm. No han aparecido nuevos linfonodos.
Impresión diagnóstica: Pequeños nódulos pulmonares bilaterales estables en número y tamaño. Linfonodos mediastínicos, con leve disminución de tamaño de los linfonodos periesofágicos.